Informe de TC de tórax
Hallazgos: Árbol traqueo bronquial principal permeable, con secreciones en tráquea, bronquio principal izquierdo e impactaciones mucosas de vía aérea distal. Signos de lobectomía superior izquierda. Nódulos pulmonares bilaterales sin cambios de tamaño respecto a estudio previo (imágenes 85, 132, 148, 165, 173, 176, 181, 183 y 191). Pequeño quiste aéreo del lóbulo inferior derecho, sin cambios (imagen 228) Bandas atelectásicas en lóbulo inferior izquierdo y lóbulo medio. Tenue patrón de atenuación en mosaico pulmonar bilateral, con leve menor calibre de estructuras vasculares en el pulmón izquierdo y algunas áreas de vidrio esmerilado en relación a atelectasias en el pulmón derecho. No se observa derrame pleural. Leve derrame pericárdico, sin cambios. Corazón de tamaño normal. Grandes vasos mediastínicos de calibre y trayecto normales. Discreta ateromatosis calcificada aortica. No se observa linfonodos mediastínicos aumentados de tamaño. Esqueleto torácico sin lesiones traumáticas ni infiltrativas. Pequeña hernia hiatal por deslizamiento. Tiroides levemente aumentada de tamaño.
Impresión: Control de nódulos pulmonares, sin variaciones respecto a estudio previo. Resto sin cambios significativos.